Hallazgos:
Leve artefacto por movimiento respiratorio. Árbol traqueobronquial principal permeable. No se observa focos de condensación. Nódulos sólidos de 5 mm (I:232) en segmento basal posterior y de 7 mm (I:192) en el segmento basal lateral del lóbulo inferior derecho. En el segmento medial del LM se observa otro nódulo sólido de 4 mm (I:121) y dos pequeños nódulos de 2 mm (imagen 131). Pequeña atelectasias subsegmentarias de la língula inferior. Superficies pleurales y pericardio sin alteraciones. Corazón de tamaño normal. Principales vasos mediastínicos de calibre normal. El tronco de la arteria pulmonar mide 29 mm de diámetro. No se observa adenopatías mediastínicas ni axilares. No se observa lesiones óseas traumáticas ni destructivas en el esqueleto visualizado. Pequeña hernia hiatal.

Impresión diagnóstica:
Pequeños nódulos pulmonares derechos de naturaleza indeterminada.